ANTECEDENTES CLINICOS. TBC en tratamiento. Dehiscencia toraco-centesis. HALLAZXGOS: Respecto a examen previo ha desaparecido el derrame pleural derecho y persiste una colección hidroaérea de moderada cuantía en el espacio pleural izquierdo, que se asocia a engrosamientos nodulares del plano pleural especialmente hacia anterior. Hay pérdida de los planos adiposos subpleural e intercostal de la pared torácica izquierda, lo que se asocia a un importante engrosamiento del plano músculo aponeurótico de la pared torácica, presencia de burbujas de gas y colecciones líquidas irregulares inter e intramusculares, exteriorizándose a través de un trayecto fistuloso al plano epidérmico a nivel infraescapular izquierdo. En relación a la colección pleural en pared torácica descrita hay evidencias de reacción perióstica del tercer al octavo arcos costales izquierdos, sin evidencias de disrupción de la cortical ósea. Árbol traqueo bronquial principal permeable. Persisten opacidades parenquimatosas del campo pulmonar izquierdo, con broncograma aéreo e importante disminución de volumen, compatibles con atelectasias. Hemidiafragma izquierdo moderadamente elevado. Aorta, arteria pulmonar de calibre normal. Adenopatías prevasculares de hasta 8 mm de diámetro. Se ha retirado tubo pleural izquierdo.

Impresión:
Colección hidroaérea que compromete el espacio pleural y la pared torácica izquierda, asociada a reacción perióstica de arcos costales correspondientes y a un trayecto fistuloso hacia la piel. Ha desaparecido el derrame pleural derecho. Adenopatías mediastínicas reactivas.